TC de tórax

Hallazgos:
Vía aérea central permeable. No se observan focos de condensación ni nódulos sospechosos. Pequeño nódulo sólido poligonal de 2 mm adyacente a la cisura mayor izquierda (imagen 115), con las características de un linfonodo intrapulmonar. Superficies pleurales sin alteraciones. Corazón de tamaño normal. No se observa derrame pericárdico. Grandes vasos mediastínicos de trayecto y calibre normales. No se observan adenopatías mediastínicas, hiliares ni axilares. No se observa lesiones óseas infiltrativas evidentes en el esqueleto torácico. Fractura antigua del 3ª arco costal anterior izquierdo. En el segmento visible del abdomen superior destaca la presencia de ascitis y dilatación en rango patológico de asas de intestino delgado hasta 49 mm, sin identificarse de un factor obstructivo en este estudio no dirigido. Estómago no distendido.

Impresión:
Estudio sin evidencia diseminación intratorácica del primario conocido. Ascitis y dilatación en rango patológico de asas de intestino delgado, hallazgo que se sugiere estudiar dirigidamente con TC de abdomen pelvis con contraste de estimarse necesario.